INFORME DE TC DE TÓRAX

HALLAZGOS:
Traquea y bronquios permeables y de calibre normal. No se observan nódulos pulmonares. Superficies pleurales normales. Grandes vasos de configuración y calibre conservado. Corazón de tamaño normal. Catéter de quimioterapia con extremo en vena cava superior. Linfonodos mediastínicos sin alteraciones.

IMPRESIÓN DIAGNÓSTICA:
Examen sin hallazgos de diseminación secundaria intratorácica.